TC DE TÓRAX
HALLAZGOS: En esqueleto torácico no se demostró lesiones traumáticas , ni destructivas. El corazón y grandes vasos mediastino son de calibre y trayecto normal. No hay linfoadenopatías hiliares o mediastínicas. No observo derrame pleural ni pericárdico. Vía aérea central permeable. Parénquima pulmonar adecuadamente insuflado, sin imágenes de condensación o nódulos.
IMPRESIÓN: Sin hallazgos de significado patológico específico.